TOMOGRAFÍA COMPUTADA DE TÓRAX

DESCRIPCIÓN DE HALLAZGOS:
Tráquea y bronquios permeables, de calibre conservado. Numerosos nódulos pulmonares bilaterales que miden entre 3 y 10 mm, compatibles con metástasis. Gruesas bandas atelectásicas posteriores bilaterales. Derrame pleural marginal bilateral. Grandes vasos del mediastino de trayecto y calibre conservado. Corazón de tamaño normal. Adenopatía paratraqueal superior derecha de 14 mm, de estructura heterogénea. Cambios quirúrgicos en la región cervical en relación al lecho tiroideo, con un catéter de drenaje a este nivel y aumento de densidad de los tejidos adyacentes, mayor de la región paratraqueal. No se observan masas ni adenopatías a este nivel. No se observa colecciones definidas. Neumomediastino de predominio anterior, moderado. Lesión lítica con imagen de partes blandas asociado en la arco anterior de la quinta costilla derecha de 3,8 x 2,6 cm de diámetro aproximadamente. No se observan otras lesiones óseas.

IMPRESIÓN:
Numerosos nódulos pulmonares compatibles con metástasis. Metástasis óseas de la quinta costilla derecha. Adenopatía paratraqueal derecha. Cambios quirúrgicos en el cuello y neumomediastino. Bandas atelectásicas posteriores y derrame pleural marginal bilateral.